TOMOGRAFÍA COMPUTADA DE TÓRAX
HALLAZGOS: Tráquea y bronquios principales permeables. No se observa focos de condensación. Nódulos pulmonares menores de 5 mm, sin cambios significativos respecto a estudio previo. No se observa nuevos nódulos. Superficies pleurales y pericardio normales. Corazón de tamaño normal. Grandes vasos mediastínicos de calibre y trayecto conservado. Placas de ateromas calcificadas en aorta. Algunos linfonodos mediastínicos e hiliares menores de 10 mm, sin variaciones significativas. Esqueleto torácico sin lesiones infiltrativas ni traumáticas evidentes. Persistencia de los nódulos tiroideos derechos hipodensos.
IMPRESIÓN: Pequeños nódulos pulmonares bilaterales, sin cambios respecto a examen previo. Ateromatosis aórtica. Nódulos tiroideos derechos.